TC DE TÓRAX

HALLAZGOS:
Árbol traqueo-bronquial principal permeable. Pulmones adecuadamente insuflados, sin imágenes de condensación. En el lóbulo medio se observan 3 nódulos (imágenes 62, 70 y 81), el mayor de 4 mm, sin cambios en comparación a examen previo. Superficies pleurales y pericardio sin alteraciones. Corazón de tamaño normal. Grandes vasos mediastínicos de trayecto y calibre normales. Aorta con calcificaciones en su pared. El tronco de la arteria pulmonar mide 23 mm. No se observan linfonodos mediastínicos aumentados de tamaño. Esqueleto torácico sin lesiones óseas destructivas. En riñón izquierdo presenta contornos lobulados y una imagen quística de 38 mm en su polo inferior.

IMPRESIÓN:
Nódulos pulmonares sin cambios en comparación a examen previo. Quiste renal izquierdo.